INFORME DE TC DE TÓRAX
HALLAZGOS: Tráquea y bronquios de calibre normal, permeables. Leve dilatación bronquial bibasal. Bandas atelectásicas en lóbulos inferiores, lóbulo medio y en língula. Nódulo de 4 mm en el segmento anterior del lóbulo superior derecho subpleural (Imagen 182) No se observan áreas de condensación. Espacios pleurales sin evidencias de derrame. Corazón de tamaño normal. Arteria pulmonar de calibre normal. Aorta de calibre normal, levemente elongada, con placas de ateroma en las paredes. Calcificaciones en arterias coronarias. No se identifica adenopatías mediastínicas ni axilares. No se identifica lesiones óseas de carácter destructivo. Enfisema tiroideo, posiblemente post quirúrgico. Pequeña lesión focal hipodensa hepática en el segmento IV, de aspecto quístico. Discreta dilatación de la vía biliar intrahepática. Lesiones quísticas simples en espesor cortical de ambos riñones de hasta 5 cm.
IMPRESIÓN: Nódulo pulmonar en lóbulo superior derecho, indeterminado. Ateromatosis aortocoronaria.